HALLAZGOS:
Tráquea y grandes bronquios permeables, secreciones adosadas a la pared de la tráquea. Valoración del parénquima pulmonar limitada por adquisición en espiración y movimiento respiratorio, en esta condiciones no se reconoce focos de consolidación, existe opacidades en vidrio esmerilado y atelectasia de predominio basal posterior, lo que es atribuible a la adquisición en espiración. Corazón de tamaño normal. Calcificación moderada del arco aórtico. Troncos supraaórticos tortuosos permeables en segmentos incluidos en este estudio. Bocio difuso nodular. Ganglios calcificados en hilio pulmonar izquierdo y nódulo calcificado en lóbulo superior izquierdo, residuales. Hernia hiatal por deslizamiento que contiene parte del fundus gástrico.

IMPRESIÓN DIAGNÓSTICA:
Ateromatosis aórtica. Hernia hiatal. Bocio nodular.